TC de tórax

Hallazgos:
Árbol traqueo bronquial principal permeable. Escasas secreciones en tráquea inferior, que se modifica tras la administración post tos. Persisten múltiples nódulos pulmonares, sin variaciones significativas respecto a estudio previo, han aparecido dos nódulos basales derechos de 6 y 2 mm (imagen 244 y 229 de la serie 1). No se observan imágenes de condensación. Persiste leve enfisema para septal en ambos lóbulos superiores. Superficies pleurales y pericardio sin alteraciones. Grandes vasos mediastínicos de calibre y trayecto conservado. Ateromatosis coronaria. Adenopatía paracardiaca derecha, de mayor tamaño respecto a estudio previo, mide 11 mm de eje menor (media 7 mm). No se observan otros linfonodos mediastínicos, supraclaviculares ni axilares aumentados de tamaño. Resto sin variaciones.

Impresión:
Control de neoplasia con implantes pulmonares, la mayoría de los cuales permanece estable, aparición de dos nódulos pulmonares basales derechos. Aumento de tamaño de adenopatía paracardíaca derecha. Enfisema pulmonar. Resto sin cambios.